Informe de TC de tórax

Descripción de hallazgos:
No se observa focos de condensación ni nódulos pulmonares de carácter sospechoso. Nódulo de 3 mm (imagen 192) en el segmento lateral del lóbulo medio. Superficies pleurales y pericárdica sin alteraciones. Corazón de tamaño normal. Grandes vasos mediastínicos de calibre y trayecto normales. Placas de ateroma parcialmente calcificadas en el arco aórtico y aorta descendente. Pequeñas adenopatías paracardíacas derechas hasta 6 mm. No se observa otros linfonodos mediastínicos aumentados de tamaño. Esqueleto torácico sin lesiones traumáticas ni infiltrativas evidentes. Muy pequeños nódulos hipodensos tiroideos.

Impresión:
Pequeño nódulo pulmonar del lóbulo medio, de carácter inespecífico. Pequeñas adenopatías paracardíacas derechas. Ateromatosis aórtica.